TC de tórax

Antecedentes clínicos:
Etapificación neoplasia de recto con metástasis hepáticas. Descartar tromboembolismo pulmonar.

Hallazgos:
En el territorio vascular pulmonar no se observan defectos de llene sospechosos de trombos. El tronco de la arteria pulmonar es de calibre normal, mide 22 mm. Corazón de tamaño normal. La relación VD - VI es menor de 1. Aorta torácica de trayecto y calibre conservado. Tráquea y bronquios permeables, de calibre normal. Enfisema pulmonar centrolobulillar y paraseptal con bulas superiores de hasta 5,9 cm, la mayor de ellas en el ápice derecho. También se observa una bula basal izquierda de 3,7 cm. No se observan focos de condensación. Bandas atelectásicas basales posteriores, más evidentes en el lado derecho. No se observan nódulos sospechosos. Nódulo cisural izquierdo en la región alta, de 8 mm, con mayor probabilidad un linfonodo. Adenopatías periesofágicas de hasta 16 mm, ovaladas, homogéneas y de contornos bien delimitados. No se observan adenopatías hiliares. Adenopatías cervicales inferiores izquierdas de similares características, de hasta 13 mm de diámetro. Mínima cantidad de líquido pleural derecho. No se observan lesiones óseas destructivas o infiltrativas.

Impresión:
Examen sin hallazgos sugerentes de tromboembolismo pulmonar. Adenopatías periesofágicas y cervicales inferiores izquierdas. Enfisema pulmonar. Atelectasias basales bilaterales. Nódulo cisural izquierdo con aspecto de un linfonodo.